TOMOGRAFÍA COMPUTADA DE TÓRAX
DESCRIPCIÓN DE HALLAZGOS: Leve artefacto de movimiento respiratorio. Vía aérea principal permeable. No se observan focos de condensación. Pequeños nódulos pulmonares bilaterales, el mayor de 5 mm en segmento basal lateral de lóbulo inferior izquierdo. No se observa derrame pleural. Grandes vasos mediastínicos de calibre conservado. Corazón de tamaño normal. Linfonodos mediastínicos de tamaño normal. Imágenes nodulares hipodensas tiroideas, la mayor de 19 mm a izquierda.
IMPRESIÓN DIAGNÓSTICA: Pequeños nódulos pulmonares bilaterales, de naturaleza indeterminada. Nódulos tiroideos.